Descripción de hallazgos:
Árbol traqueo-bronquial principal permeable. Masa pulmonar en segmento lateral del lóbulo medio que mide 85 mm y su diámetro mayor en el plano axial (imagen 164, serie 2), que se proyecta hacia el hilio, con amputación del bronquio segmentario y de las ramas de la arteria pulmonar, además de disminución de calibre del bronquio lobar, presenta contornos lobulados y baja densidad. Masa pulmonar subpleural en segmento ápico- posterior del lóbulo superior izquierdo de 38 mm x 27 mm (imagen 45), que previamente medía 30 mm. Múltiples nódulos confluentes en segmento anterior de lóbulo superior izquierdo, que mide 21 mm en su eje mayor (imagen 79). Nódulo pulmonar cavitado en segmento anterior de lóbulo superior derecho de 26 mm (imagen 69), sin cambios significativos. Nódulo sólido de 8 mm en el segmento superior del lóbulo inferior derecho, impresiona de mayor tamaño. Discreto engrosamiento septal liso en el pulmón derecho. Superficie pleural y pericardio sin alteraciones. Corazón de tamaño normal. Grandes vasos mediastínicos de trayecto y calibre normal. El tronco de la arteria pulmonar mide 22 mm. Defecto de llene central hipodenso en rama de la arteria pulmonar para el segmento basal anteromedial del lóbulo inferior izquierdo, sugerente de trombo en este estudio no angiográfico. Adenopatías hiliares bilaterales, paratraqueales superiores e inferiores bilaterales, subcarinal, subaórtica y supraclaviculares bilaterales, estas últimas a derecha constituyen un conglomerado; las de mayor tamaño se ubican en grupo hiliar derecho, de 32 x 25 mm. Esqueleto torácico sin lesiones traumáticas ni destructivas. Nódulo calcificado en el lóbulo tiroideo derecho de 14 mm.

Impresión:
Masas y nódulos pulmonares de probable origen neoplásico, con mayor compromiso del lóbulo medio, algunas de mayor tamaño que en estudio previo. Adenopatías mediastínicas, hiliares y supraclaviculares. Tromboembolismo pulmonar de aspecto reciente segmentario basal izquierdo, sin signos de sobrecarga ventricular derecha. Nódulo tiroideo derecho.